TC de tórax

Descripción de hallazgos:
Árbol traqueo-bronquial principal permeable. Parénquima pulmonar sin imágenes de condensación ni signos de enfermedad intersticial. Nódulo sólido de 4 mm en segmento lateral del lóbulo medio (imagen 170), con características de linfonodo intrapulmonar. Superficie de pleural y pericardio sin alteraciones. Corazón de tamaño conservado. Grandes vasos mediastínicos de trayecto calibre conservado. Pequeña calcificación en la raíz aórtica y arco aórtico. Placa ateroma no calcificada en el origen de la subclavia izquierda. Pequeñas hernias diafragmáticas posteriores bilaterales, con contenido adiposo, sin signos de complicación. Quiste hepático en segmento VIII, mide 10 mm.

Impresión:
Sin signos sugerentes de compromiso pleuropulmonar o de la vía aérea en relación a enfermedad del tejido conectivo. Nódulo pulmonar del lóbulo medio, con aspecto de linfonodo intrapulmonar. Ateromatosis aortica y de la arteria subclavia izquierda.